TC de tórax

Hallazgos:
Árbol tráqueo bronquial principal permeable. No se observan focos de condensación. Pequeño nódulo sólido paracisural en el segmento anterior del LSD que mide 4 mm (imagen 78), sin cambios respecto a examen previo. Derrame pleural izquierdo laminar, de aspecto residual, asociado a pequeñas bandas atelectásicas basales izquierdas. En el aspecto posterior de la base pulmonar izquierda se observa un área de engrosamiento nodular pequeño de máximo de 9 mm. Pericardio normal. Corazón de tamaño normal. Aorta y grandes vasos mediastínicos sin alteraciones. No se observan linfonodos mediastínicos mayores a 10 mm. Esqueleto torácico sin lesiones traumáticas ni destructivas evidentes.

Impresión:
Derrame y engrosamiento pleural izquierdo, laminar, de aspecto residual. Pequeño nódulo pulmonar derecho de naturaleza indeterminada.